TOMOGRAFÍA COMPUTADA DE TÓRAX
HALLAZGOS: Vía aérea principal permeable con escasas secreciones. Traqueostomía con tubo traqueal bien situado. Han aparecido algunas opacidades mal delimitadas con dilatación bronquial y retracción pleural asociadas en el lóbulo superior derecho y língula, consistente con neumonía organizada. Aumento del derrame pleural a derecha, actualmente de moderada a severa cuantía, con signos de loculación , tabiques y un nivel hematocrito lo que indica componente hemático. Persiste derrame pleural izquierdo leve, de similar cuantía. Atelectasias pasivas lobar inferior derecha y parciales pero casi completas del lóbulo medio y LII , con bronquios centrales permeables, algunas imágenes de impactación mucosa distal en el lóbulo inferior derecho. Corazón de tamaño normal. No se observa derrame pericárdico. Grandes vasos mediastínicos de trayecto y calibre normales. extensas placas de ateroma aórticas parcialmente calcificadas Sonda de alimentación por esófago torácico, avanzada a abdomen. Aumento de tamaño de la adenopatía paratraqueal inferior izquierda, actualmente de 14 mm. Resto del estudio sin variaciones.
IMPRESIÓN DIAGNÓSTICA: Múltiples opacidades pulmonares nuevas con aspecto de neumonía organizada. Aumento del derrame pleural derecho, actualmente moderado a severo, organizado y con componente hemático. Atelectasia lobar inferior izquierda y parciales pero casi completas del lóbulo medio y lóbulo inferior izquierdo. Aumento de tamaño de la adenopatía paratraqueal inferior izquierda.